Informe de TC de tórax
Descripción de hallazgos: Aorta torácica de calibre y trayecto conservados en todos sus segmentos. No se identifica signos de disección aórtica, hematoma intramural ni ulcera perforada en los segmentos explorados. Troncos supraaórticos, tronco celíaco, arteria mesentérica superior y arterias renales permeables en su origen. Tronco de la arteria pulmonar permeable, de calibre normal, mide 27 mm de diámetro. Presenta una pequeña dilatación sacular en su pared lateral izquierda de 17 x 5 mm, ubicada a 35 mm de la bifurcación, que contacta en tercio medio de la arteria coronaria DA. Corazón de tamaño normal. No se identifica adenopatías mediastínicas Superficies pleurales y pericardio sin alteraciones. Árbol traqueo-bronquial principal permeable. No se identifica imágenes de condensación ni nódulos pulmonares sospechosos. Bandas atelectásicas en la língula. Esqueleto torácico sin lesiones traumáticas ni infiltrativas. Hernia de la pared abdominal, en la línea media supraumbilical, con defecto parietal de 25 mm, con protrusión del tejido adiposo en saco de 58 mm, sin signos de complicación.
Impresión: Pequeño aneurisma del tronco de la arteria pulmonar. Hernia de la línea media supraumbilical, sin signos de complicación.